Descripción de hallazgos:
Se obtuvo adecuado contraste de la arteria pulmonar y sus ramas. El tronco de la arteria pulmonar tiene un calibre transverso de 2.6 cm. En relación al estudio previo se advierte que persisten la mayoría de los defectos de llene visibles en arterias pulmonares si bien de menor tamaño, persistiendo a nivel de lóbulo superior izquierdo, la región central del lóbulo inferior izquierdo y la língula. Se ha hecho evidente un trombo no oclusivo, anteriormente no visible, en la bifurcación de la rama interlobar a derecha. Derrame pleural bilateral, mayor que en estudio previo, moderado a izquierda y leve a derecha, determina atelectasia prácticamente total del lóbulo inferior izquierdo y parcial del lóbulo inferior derecho. Corazón de tamaño normal, relación de diámetro entre ventrículo derecho-ventrículo izquierdo menor a 1, no hay derrame pericárdico. Calcificaciones del plano valvular y mitral. La tráquea y vía aérea central se ven permeables, hay artefacto de movimiento respiratorio lo que dificulta la evaluación del parénquima. En estas condiciones no observo masas ni áreas de consolidación.

Impresión:
Control de tromboembolismo pulmonar, con disminución de tamaño de la mayoría de los trombos, ha aparecido un nuevo defecto de llene a nivel de la bifurcación interlobar derecha. Ha aumentado derrame pleural izquierdo. Resto sin variación significativa.